Descripción de hallazgos: Árbol tráqueo-bronquial principal permeable. Grandes vasos mediastínicos de trayecto y calibre normal. Pulmones disminuidos de volumen. Compromiso parenquimatoso pulmonar caracterizado por áreas de aumento de la densidad en vidrio esmerilado, asociado a bronquiolectasias por tracción y reticulo intralobulillar con predominan en segmentos basales bilaterales. No se observa panalización. No se visualiza sombras de condensación. Nódulo calcificado en segmento anterior del LSI No se observa derrame pleural. Multiples linfonodos mediastínicos de menos de 10 mm. paratraqueales inferiores y subcarinales. Corazón de tamaño normal.
Impresión: Enfermedad pulmonar difusa con elementos de fibrosis, el patrón puede corresponder a NSIP fibrosa o UIP. Nódulo de aspecto benigno.